TC de tórax

Hallazgos:
Examen técnicamente adecuado, con buena opacificación de la arteria pulmonar y sus ramas. Se observa defecto de llene compatible con trombo ubicado a nivel de la rama interlobar derecha con extensión parcial hacia ramas subsegmentarias de segmentos basales posterior y lateral del LID. Tronco de la arteria pulmonar de 27 mm de diámetro. Cámaras cardiacas de tamaño conservado, con relación VD/VI menor a 1. Grandes vasos mediastínicos sin alteraciones. Ateromatosis cálcica de la aorta. No se observan linfonodos mediastínicos aumentados de tamaño. Superficies pleurales y pericardio sin alteraciones. Árbol traqueo-bronquial principal permeable. Pulmones adecuadamente insuflados, sin imágenes de condensación. En ambos campos pulmonares se observan algunos nódulos distribuidos al azar, menores de 5 mm. Incidentalmente se observa vesícula biliar con algunos cálculos calcificados de hasta 39 mm.

Impresión:
Hallazgos compatibles con tromboembolismo pulmonar de rama interlobar y ramas subsegmentarias basales derechas, sin signos de sobrecarga ventricular. Nódulos pulmonares de naturaleza indeterminada. Colelitiasis.